Tomografía computada de tórax

Hallazgos:
Vía aérea central permeable. Leve engrosamiento del intersticio peribronquial. Engrosamiento septal liso apical y bibasal. Vidrio esmerilado en aspecto declive de lóbulos superiores e inferiores. Atelectasias subsegmentarias en ambos lóbulos inferiores. Leve derrame pleural bilateral. Corazón de tamaño normal. Calcificaciones coronarias. Leve derrame pericárdico. Grandes vasos mediastínicos de calibre normal. Vasos supraaórticos elongados. Origen común de tronco braquiocefálico derecho y ACC izquierda como variante. Algunas placas de ateromas calcificadas parietales aórticas y supraaórticas. No se observa linfonodos mediastínicos mayores de 10 mm. Linfonodos prominentes periesofágico y retrocural derecho de 7 mm. Pequeña hernia hiatal. No se observa lesiones óseas de aspecto agresivo. Cambios degenerativos dorsolumbares.

Impresión diagnóstica:
Signos de edema pulmonar asociados a leve derrame pleural bilateral. Leve derrame pericárdico. Ateromatosis aortocoronaria y supraaórtica.